Descripción de hallazgos:
Vía aérea principal permeable. No se observa imágenes de condensación. Bandas atelectásicas en los lóbulos inferiores. No se observa derrame pleural. Grandes vasos mediastínicos de trayecto y calibre conservados. Corazón de tamaño normal. Linfonodos mediastínicos de tamaño normal. Pequeñas hernias diafragmáticas posteriores bilaterales, con contenido adiposo. Reservorio en pared torácica anterior derecha, con catéter con extremo en vena cava superior.

Impresión:
Examen sin evidencias de diseminación intratorácica de enfermedad de base.